Tomografía computada de tórax
Hallazgos: Tubo endotraqueal a 43 mm de la carina. Árbol tráqueo-bronquial principal permeable. Dos tubos de drenaje pleural, uno ingresando por la cara lateral de la pared torácica derecha, con extremo superior a nivel del tercio superior y a izquierda ingresando por la cara lateral de la pared torácica con extremo distal a nivel del segmento inferior de la língula. Derrame pleural bilateral de moderada cuantía, mayor a izquierda, asociado a condensaciones en ambos lóbulos inferiores. Opacidades en vidrio esmerilado, mal delimitadas a nivel de ambos hilios No se observa linfonodos mediastínicos aumentados de tamaño. Grandes vasos mediastínicos de trayecto y calibre normal. Corazón de tamaño normal. Fractura en el arco anterior de las costillas cuarta, quinta y sexta derecha y arco posterior de la primera.
Impresión: Moderado derrame pleural bilateral, mayor a izquierda asociado a condensaciones de ambos lóbulos inferiores (no es posible precisar si corresponden solo a atelectasia pasiva o focos neumonicos). Fracturas costales multiples.